DESCRIPCIÓN DE HALLAZGOS:
Árbol tráqueo-bronquial principal permeable. Grandes vasos mediastínicos de trayecto y calibre normal. Pulmones bien insuflados, sin imágenes de condensación. Pequeño nódulo periférico en segmento basal anterior de 4 mm, sin cambios. Pequeño nódulo también periférico del segmento lateral del lóbulo medio de 3 mm. Opacidad nodular lingular de 4 mm, No se observa derrame pleural. Linfonodo mediastínico superior aumentado levemente de tamaño, mide 9 mm. Corazón de tamaño normal.

IMPRESIÓN:
Nódulo del segmento basal anterior, sin cambios al comparar con exámenes previos. Pequeño nódulo en el lóbulo medio de naturaleza indeterminada. Linfonodo mediastínico superior levemente aumentado de tamaño.